HALLAZGOS: Vía aérea principal permeable. No se observa focos de condensación. No se identifican nódulos mayores a 4 mm. Atelectasias subsegmentarias en el segmento apical del lóbulo inferior izquierdo. Superficies pleurales y pericardio sin alteraciones. Corazón de tamaño normal. Grandes vasos mediastínicos de calibre y trayecto normales. No se observan adenopatías mediastínicas. Linfonodos adyacentes al esófago, estables en tamaño. Catéter de quimioterapia en región pectoral izquierda.
IMPRESIÓN: Control de Ca de colon sin evidencias de diseminación intratorácica.